Informe de TC de tórax
Antecedentes: Disnea. Obs tromboembolismo pulmonar.
Descripción de hallazgos: Defectos de llene lobares y segmentarios bilaterales que afectan todos los lóbulos compatibles con tromboembolismo. El tronco de la arteria pulmonar mide 35 mm. Corazón con aumento de tamaño de las cavidades derechas, sin trombos. Aorta de trayecto y calibre conservado. Placas de ateroma en la pared aórtica y en arterias coronarias. Leve cantidad líquido pericárdico, algo mayor que lo habitual. Vía aérea permeable. Parénquima sin focos de condensación o nódulos mayores de 5 mm. No se observa derrame pleural. Linfonodos hiliares y mediastínicos de tamaño normal. Tiroides levemente aumentada de tamaño. Estructura ósea sin lesiones destructivas o infiltrativas.
Impresión diagnóstica: Extenso tromboembolismo pulmonar con signos de sobrecarga ventricular derecha. Aumento de calibre de la arteria pulmonar